Tomografía computada de tórax

Hallazgos:
Árbol traqueo-bronquial principal permeable. Pulmones sin imágenes de condensación ni nódulos sospechosos. Nódulos calcificados de 3 mm en el segmento apical del LSD (imagen 46) y de 2 mm en el segmento basal posterior del LID (imagen 108), sin cambios. Opacidades lineales irregulares basales bilaterales, posiblemente por fenómenos hipoventilatorios. Superficies pleurales y pericardio sin alteraciones. Corazón de tamaño normal. Grandes vasos mediastínicos de trayecto y calibre normales. No se observan linfonodos mediastínicos aumentados de tamaño. Esqueleto torácico sin lesiones traumáticas ni infiltrativas evidentes. Hemangioma en el cuerpo vertebral de T10. Nódulo tiroídeo izquierdo de 10 mm.

Impresión diagnóstica:
Examen sin hallazgos sugerentes de diseminación en el tórax. Nódulo tiroideo izquierdo. Hemangioma vertebral.